Antecedentes clínicos de EPOC Hallazgos. Tráquea y bronquios de calibre normal, permeables. Leve engrosamiento de las paredes bronquiales bilateral. Leve enfisema paraseptal en ambos lóbulos superiores. Banda atelectásica subsegmentaria en ambos lóbulos inferiores. Pequeño foco de fibrosis focal en el lóbulo inferior derecho en relación a gruesos osteofitos vertebrales. No se observa derrame pleural. Corazón de tamaño normal. Calcificaciones en arteria coronarias. Aorta de calibre y trayecto normales, con pequeñas placas de ateroma calcificadas en las paredes, al igual que en origen de la arteria subclavia izquierda. Troncos vasculares supraaórticos de calibres normales. No se identifican adenopatías en el mediastino. Cambios degenerativo de columna dorsal. No se observan lesiones óseas destructivas.

Impresión:
Leve enfisema pulmonar. Pequeño foco de fibrosis periosteofito en el lobulo inferior derecho Leve ateromatosis aorto coronaria.